Tomografía computada de tórax
Descripción de hallazgos: En el mediastino persiste la imagen de una colección en la región anterior que rodea al ascenso gástrico y presenta líquido y gas en su interior. Esta colección se ubica por delante y en las regiones laterales. La colección descrita presenta pequeña cantidad de contenido hiperdenso en la región ínfero-lateral que puede corresponder a contenido hemático. Llama la atención que el contenido aéreo de ella impresiona relacionarse intimamente con el del lumen del esófago en la región más superior a la altura del manubrio esternal y parecen estar comunicados. Corazón aumentado de tamaño, con ateromatosis de arterias coronarias. Ateromatosis aórtica. En el hemitórax derecho persiste derrame pleural loculado, sin variaciones significativas. Condensación en el lóbulo inferior derecho. Leve condensación pulmonar subpleural basal posterior izquierda. Nódulo calcificado en el lóbulo inferior izquierdo.
Impresión diagnóstica: Esofagectomía. Ascenso gástrico. Colección mediastínica con líquido y gas en su interior y escasa cantidad de contenido aparentemente hemático. Derrame pleural derecho loculado. Condensación pulmonar basal bilateral, mayor a derecha. Ateromatosis aórtica y de arterias coronarias. Corazón aumentado de tamaño.